Tomografía computada de tórax
Hallazgos: Árbol traqueobronquial principal permeable. Persiste leve a moderado derrame pleural derecho con burbujas en su espesor, lo que indica tabicación, y engrosamiento pleural, asociado moderado neumotorax ipsilateral. Catéter tipo pig tail intercostal derecho, con extremo en la base, en el espesor del derrame pleural. Existe reexpansión del lóbulo superior derecho, del segmento medial del lóbulo medio y del segmento basal medial ipsilateral, persistiendo atelectasia y condensación en los restantes segmentos del pulmón derecho. Pulmón izquierdo sin imágenes de condensación ni nódulos sospechosos. No se observa derrame pleural a izquierda ni neumotórax. Grandes vasos mediastínicos de calibre y trayecto conservados. El tronco de la arteria pulmonar mide 23mm de diámetro. Cámaras cardiacas de tamaño normal. Linfonodos mediastínicos y de la cadena mamaria levemente aumentados de tamaño. Esqueleto torácico sin lesiones de aspecto agresivo.
Impresión: Moderado hidroneumotorax derecho, con catéter de drenaje en el espesor del derrame. Atelectasia y condensación en el lóbulo inferior derecho y lóbulo medio.